TC de tórax
Descripción de hallazgos: Árbol traqueo-bronquial principal permeable. Traqueocele posterior derecho de hasta 6 mm. Pequeñas atelectasias lineales bibasales. No se observan imágenes de condensación ni nódulos mayores de 4 mm. Opacidades mal definidas en vidrio esmerilado en el lòbulo inferior izquierdo Superficies pleurales y pericardio sin alteraciones. Corazón de tamaño normal. Grandes vasos mediastínicos de trayecto y calibre normales. No se observan linfonodos mediastínicos aumentados de tamaño. Esqueleto torácico sin lesiones.
Impresión diagnóstica: Examen sin hallazgos patlògicos